Tomografía computada de tórax

Descripción de hallazgos:
Árbol traqueo-bronquial principal permeable. Engrosamiento bronquial bilateral No se observan imágenes de condensación. Se observan al menos 10 nódulos pulmonares pequeños, el mayor de ellos de 7 mm ubicado en el lóbulo inferior derecho (imagen 98). El resto de los nódulos miden 4 mm o menos. Superficies pleurales y pericardio sin alteraciones. Corazón de tamaño normal. Grandes vasos mediastínicos de trayecto y calibre normales. No se observan linfonodos mediastínicos o hiliares aumentados de tamaño. Algunas lesiones escleróticas en cuerpos vertebrales dorsales. Espondilosis dorsal. No se observan lesiones traumáticas ni infiltrativas evidentes.

Impresión:
Signos inflamatorios bronquiales. Nódulos pulmonares de naturaleza indeterminada.